Informe de TC de tórax

Hallazgos:
Árbol tráqueo-bronquial principal permeable. Arquitectura pulmonar conservada, sin imágenes de condensación, nódulos ni derrame pleural. Pericardio y pleura sin alteraciones. Corazón de tamaño normal. Pequeñas calcificaciones en el plano valvular aórtico y del anillo de la válvula mitral. Grandes vasos mediastínicos y supraaórticos de trayecto y calibre normal. Placas parietales aórticas calcificadas y coronarias No se observa linfonodos mediastínicos aumentados de tamaño. Esqueleto torácico sin lesiones. Nódulos tiroideos bilaterales. Lesión hipodensa renal derecha.

Impresión:
Ateromatosis cálcica aórtica y coronaria. Bocio nodular. Posible quiste renal derecho.